Informe de TC de tórax
Hallazgos: Aorta torácica de calibre y trayecto conservados en todos sus segmentos. No se observan dilataciones aneurismáticas ni flaps de disección. Tronco de la arteria pulmonar de 24 mm de diámetro. Corazón de tamaño normal. Linfonodos mediastínicos de tamaño normal. Superficies pleurales sin alteraciones. Leve derrame pericárdico. Árbol traqueo-bronquial principal permeable. No se observan focos de condensación ni nódulos tos pulmonares de carácter sospechoso. atelectasias subsegmentarias en ambos lóbulos inferiores. Esqueleto torácico sin lesiones traumáticas ni infiltrativas evidentes. En tercio medio de vena subclavia derecha se identifica estenosis de esta con atrapamiento de la vena entre la clavicula y la primera costilla. Se asocia a circulación colateral venosa ipsilateral.
Impresión diagnóstica: Estudio angiográfico de aorta torácica sin evidencias de lesión vascular arterial. Signos de estenosis de vena subclavia derecha, impresiona imagenológicamente en contexto de Sd Operculo torácico. Correlacionar clínicamente. Minimo derrame pericárdico.